Informe de TC de tórax

Hallazgos:
Examen técnicamente adecuado, con buena opacificación de la arteria pulmonar y sus ramas. No se observan defectos de llene en el árbol arterial pulmonar compatibles con trombos. Tronco de la arteria pulmonar de 23 mm de diámetro. Cámaras cardiacas de tamaño conservado, con relación VD/VI < 1. Grandes vasos mediastínicos de calibre y trayecto conservado. Mínima ateromatosis aórtica y coronaria. Linfonodo hiliar izquierdo prominente, mide hasta 9 mm en su eje menor. Resto de los linfonodos mediastínicos e hiliares de tamaño conservado. Superficies pleurales y pericardio sin alteraciones. Árbol traqueo-bronquial principal permeable. No se observan focos de condensación. Nódulo subpleural sólido de 6 mm en el segmento basal posterior del lóbulo inferior derecho (imagen 284), sin cambios respecto a examen del 3 de septiembre de 1013. Atelectasia casi completa de los segmentos antero medial y lateral del lóbulo inferior izquierdo. Atelectasias subsegmentarias del segmento posterior del lóbulo inferior izquierdo y de la língula. Trazas de enfisema centrolobulillar y segmento apical del lóbulo superior derecho. Cambio degenerativos multisegmentarios de la columna dorsal.

Impresión:
Examen sin evidencias de tromboembolismo pulmonar. Atelectasia casi completa los segmentos antero medial y lateral del lóbulo inferior izquierdo. Nódulo pulmonar subpleural sólido en el lóbulo inferior derecho, sin cambios. Trazas de enfisema centrolobulillar a derecha. Mínima ateromatosis aortocoronaria.